Hallazgos:
Arteria lobar derecha y arterias segmentarias basal anteromedial y posterior izquierda presentan defecto de llene parcial, rodeado de contraste, con imagen intraluminal sugerente de tronco resto de vasos pulmonares permeables y de calibre conservado. Aorta de trayecto y calibre normales Cavidades cardíacas de características habituales. La relacion ventrículo derecho-ventriculo izquierdo es menor a 1. No observo linfonodos mediastinicos aumentados de tamaño. Tráquea y bronquios principales permeables. Condensación periférica triangular basal lobar derecha, compatible con infarto pulmonar. Condensación apical izquierda con una cavitacion central.

Impresión diagnóstica:
Hallazgos descritos compatible con Tromboembolismo pulmonar lobar inferior derecho y segmentario izquierdo, asociado a signos de infarto pulmonar basal derecho. Condensación apical izquierda cavitada. Leve derrame pleural derecho